TC de tórax
Hallazgos: El árbol traqueo bronquial se observa permeable. Enfisema centrolobulillar y paraseptal en lóbulos superiores sin cambios significativos Nódulos pulmonares pequeños menores a 3 mm, algunos calcificados sin cambios respecto a TC previos del 2011 y 2007. Sin las imágenes previas de árbol en brote. No se observan focos de condensación. No se observa linfonodos mediastínicos aumentados de tamaño. Corazón de tamaño normal. Grandes vasos normales. Aorta ascendente 33 mm, descendente 25mm. Tronco arteria pulmonar 30 mm. No se observa derrame pleural ni pericárdico. Calcificaciones de la pared áortica.
Impresión: Enfisema centrolobulillar y paraseptal de lóbulos superiores. Nódulos pulmonares sin cambios desde el año 2007.